TC DE TÓRAX
DESCRIPCIÓN DE HALLAZGOS: Árbol traqueo-bronquial principal permeable. Múltiples áreas de atenuación en vidrio esmerilado, de distribución periférica y peribroncovascular, bilaterales, difusas, algunas de ellas condensantes hacia las bases. Nódulo sólido de 7 mm, ovalado, de bordes bien definidos, ubicado en segmento lateral del lóbulo medio. Superficies pleurales y pericardio sin alteraciones. Corazón de tamaño normal. Grandes vasos mediastínicos de trayecto y calibre normales. No se observan linfonodos mediastínicos aumentados de tamaño. Esqueleto torácico sin lesiones traumáticas ni infiltrativas evidentes.
IMPRESIÓN: Focos de vidrio esmerilado bilaterales sospechosos de neumonía por COVID-19. El diagnóstico diferencial incluye otras neumonías virales. Nódulo sólido del lóbulo medio, indeterminado.